Informe de TC de tórax

Hallazgos:
Vía aérea principal permeable. Focos de condensación confluentes en lóbulo superior derecho, especialmente en el segmento apical, y en los segmentos apicoposterior y lingular del lóbulo superior izquierdo. Un foco apicoposterior del lóbulo superior izquierdo periférico presenta área hipodensa de aspecto necrótico e imagen de cavitación. Engrosamiento de las paredes bronquiales, impactaciones mucosas y opacidades centrolobulillares con distribución en "árbol en brote" bilateral hacia los lóbulos superiores. Moderado derrame pleural derecho loculado, con realce de la pleura hacia el lóbulo superior derecho. Corazón de tamaño normal. Pericardio sin alteraciones. Grandes vasos mediastínicos de trayecto y calibre normales. No se observa linfonodos mediastínicos aumentados de tamaño. Esqueleto torácico sin lesiones traumáticas ni infiltrativas evidentes.

Impresión diagnóstica:
Focos de condensación multifocales y nódulos centrolobulillares bilaterales compatibles con compromiso inflamatorio - infeccioso pulmonar. Por sus características, considerar etiología tuberculosa. Derrame pleural loculado derecho con caracteres de exudado.